INFORME DE TC DE TÓRAX
DESCRIPCIÓN DE HALLAZGOS: Árbol tráqueo-bronquial principal permeable. Grandes vasos mediastínicos de trayecto y calibre normal. Tronco de arteria pulmonar mide 27 mm. Corazón de tamaño normal. Pulmones bien insuflados, líneas atelectásicas en segmento inferior de la língula y segmento basal anteromedial del LII. Opacidad nodular triangular y aplanada en la cisura menor. No se observa derrame pleural. No se observa linfonodos mediastínicos aumentados de tamaño.
IMPRESIÓN DIAGNÓSTICA: Examen sin hallazgos significativos.